Tomografía computada de tórax

Hallazgos:
Tráquea y bronquios permeables. Escasas imágenes de enfisema pulmonar. No se observan focos de condensación. Numerosos nódulos pulmonares bilaterales, de contornos bien delimitados, algunos de ellos subpleurales, que miden entre 3 y 6 mm (al menos 20). Uno de ellos tiene morfología irregular (imagen 55), mide 6 mm. Granuloma calcificado en el lóbulo inferior izquierdo (imagen 214). Superficies pleurales normales, sin derrame. Aorta torácica y arteria pulmonar de calibre conservado. Corazón de tamaño normal. No se observan adenopatías hiliares o mediastínicas. Linfonodos cervicales inferiores y axilares normales. Estructura ósea sin lesiones destructivas o infiltrativas. Hernia de Morgagni, con contenido adiposo lateralizada a derecha.

Impresión:
Pequeños nódulos pulmonares bilaterales inespecíficos. Algunos de ellos subbpleurales corresponden a linfonodos intrapulmonares. Se sugiere controlar.